INFORME DE TC DE TÓRAX

DESCRIPCIÓN DE HALLAZGOS:
El nódulo pulmonar del lóbulo inferior derecho no presenta cambios en su morfología ni tamaño, mide 7 mm. También se observan dos pequeños nódulos en el lóbulo medio de 2 y 3 mm, también sin variaciones al comparar con estudios anteriores. Grandes vasos de configuración y calibre conservado. No se observan linfonodos hiliares o mediastínicos aumentados de tamaño. Ateromatosis aórtica. Corazón de tamaño normal

IMPRESIÓN DIAGNÓSTICA:
Control nódulos pulmonares derechos, sin cambios, al comparar con estudios previos.